Informe de TC de tórax
Hallazgos: Vía aérea principal permeable. No se observan nódulos pulmonares. Corazón de tamaño normal. . Grandes vasos mediastínicos de trayecto y calibre normales No se observan linfonodos mediastínicos aumentados de tamaño. No se observa derrame pleural. Esqueleto torácico sin lesiones óseas destructivas.
Impresión: Examen sin evidencias de diseminación intratorácica de primario conocido.